Hallazgos: Árbol traqueo-bronquial principal permeable. Pulmones adecuadamente insuflados. Escaso enfisema centrolobulillar, de predominio lóbulo superiores. Opacidades en vidrio esmerilado que comprometen todos los lóbulos pulmonares, de distribución periférica y peribroncovascular con bronquielectasias y bandas parenquimatosas subpleurales de predominio bibasales. Superficies pleurales y pericardio sin alteraciones. Tronco de la arteria pulmonar de aproximadamente 31 mm de diámetro. Corazón de tamaño normal. Ateromatosis coronaria. Grandes vasos mediastínicos de trayecto y calibre normales. Calcificaciones parietales de la aorta, arco aórtico y de vasos supraaórticos. Linfonodos paratraqueales superiores e inferiores y subcarinales de hasta 11 mm de diámetro menor, de aspecto reactivo. Extensa calcificación de ligamento longitudinal anterior, compatible con hiperostosis esquelética idiopática difusa. Esqueleto torácico sin lesiones óseas traumáticas ni destructivas. Diminución de la densidad hepática de forma difusa, compatible con infiltración grasa. Colelitiasis.
Impresión diagnóstica: Hallazgos sugerentes de neumopatía multifocal por COVID-19. Leve dilatación del tronco de la arteria pulmonar. Ateromatosis aortocoronaria y de vasos supraaórticos. Enfisema centrolobulillar. Hiperostosis esquelética idiopática difusa. Esteatosis hepática. Colecistolitiasis.